Tomografía computada de tórax
Descripción de hallazgos: Árbol traqueo-bronquial principal permeable. Pulmones adecuadamente insuflados, sin imágenes de condensación ni nódulos. Superficies pleurales y pericardio sin alteraciones. Corazón de tamaño normal. Grandes vasos mediastínicos de trayecto y calibre normales. Se identifica una arteria bronquial levemente dilatada. No se observan linfonodos mediastínicos aumentados de tamaño. Esqueleto torácico sin lesiones traumáticas ni infiltrativas evidentes. Se identifica una lesión esclerórtica en el arco posterior de la 9a costilla derecha, sugerente de foco de enostosis. Espondilosis dorsal.
Impresión: Examen sin evidencias de diseminación de lesión primaria en el tórax.